HALLAZGOS: Tráquea y bronquios principales permeables, de calibre normal. Parénquima pulmonar de estructura normal sin focos de condensación ni nódulos pulmonares mayores de 3 mm. Se mantiene nódulo calcificado en lóbulo superior izquierdo de aspecto benigno. No se observa derrame pleural. Grandes vasos de trayecto normal. La aorta ascendente mide 27 mm. y la descendente 24 mm. El tronco de la arteria pulmonar mide 26 mm. Corazón de tamaño normal. Pericardio sin alteraciones. No se observa linfonodos mediastínicos, hiliares ni parietales aumentados de tamaño.
IMPRESIÓN: Examen sin cambios significativos respecto a control previo.